TC de tórax

Hallazgos:
Tráquea y bronquios principales permeables. En el parénquima pulmonar persiste un compromiso difuso con patrón de relleno alveolar multifocal parcheado, con broncograma aéreo, sin áreas de necrosis ni cavitación y con predominio en lóbulos superiores. Respecto de estudio previo, no hay variaciones significativas. Derrame pleural bilateral, de leve mayor cuantía al comparar con estudio previo. Vía venosa izquierda por vía subclavia con extremo distal en vena cava superior. Los cortes abdominales muestran ascitis perihepática, aumento relativo de tamaño del lóbulo izquierdo y caudado y superficie hepática nodular, además de esplenomegalia. Pequeña calcificación en el lumen vesicular. Edema del tejido celular subcutáneo más visible en los cortes abdominales. Resto del estudio sin variaciones significativas.

Impresión:
Compromiso pulmonar difuso con patrón predominante de relleno alveolar, con escasa variación respecto a control previo. Signos de daño hepático crónico e hipertensión portal. Colelitiasis.